TC DE TÓRAX

HALLAZGOS:
Examen técnicamente adecuado, con buena opacificación de la arteria pulmonar y sus ramas. No se observa defectos de llene en el árbol arterial pulmonar compatibles con trombos. Tronco de la arteria pulmonar aumentado de calibre, mide 34 mm de diámetro. Cardiomegalia, a expensas del crecimiento de las aurículas, relación VD/VI > 1. Calcificación de la válvula aortica y del anillo mitral. Calcificaciones coronarias. Placas ateromatosas calcificadas en aorta en todos sus segmentos, arterias subclavias y carótidas comunes. No se observa linfonodos mediastínicos aumentados de tamaño. Superficies pleurales y pericardio sin alteraciones. Derrame pleural bilateral moderado, mayor a derecha. Árbol traqueo-bronquial principal permeable. Pulmones sin imágenes de condensación ni nódulos mayores a 4mm. Esqueleto torácico sin lesiones traumáticas ni infiltrativas evidentes. Quiste renal izquierdo de aspecto simple en el polo superior mide hasta 35mm.

IMPRESIÓN:
Examen sin evidencias de tromboembolismo pulmonar. Signos de hipertensión pulmonar. Cardiomegalia, con crecimiento biauricular. Derrame pleural bilateral, mayor a derecha. Ateromatosis aortocoronaria. Quiste renal izquierdo.